TC DE TÓRAX
ANTECEDENTES CLÍNICOS: CA de colon etapa IV. Quimioterapia. Se cuenta con informe de tomografía de agosto e imágenes de tomografía de mayo del 2015.
HALLAZGOS: Tráquea y bronquios permeables. Los nódulos pulmonares han aumentado de tamaño p.ej. El nódulo del segmento basal lateral derecho que medía 31 mm mide 40 mm. En el lado izquierdo el nódulo del segmento superior que medía 22 mm mide 38 mm y el de la región basal que medía 25 mm, mide 30 mm. Algunas nódulos pulmonares están cavitados, lo que también está presente en estudios anteriores. No se observa derrame pleural. Corazón de tamaño normal. Aterosclerosis aórtica y coronaria. No se observan adenopatías mediastínicas o hiliares. Nódulo tiroideo izquierdo. Estructura ósea sin lesiones.
IMPRESIÓN: Aumento de tamaño de nódulos pulmonares.